Informe de TC de tórax
Hallazgos: Tráquea y bronquios principales permeables. Algunos pequeños nódulos periféricos bilaterales menores a 3 mm. Opacidad nodular paracisural derecha de 6mm, posiblemente, corresponda a linfonodo. Nódulo calcificado de 2 mm en el segmento apical del lóbulo superior derecho, benigno. No se observan imágenes de condensación. No se observa derrame pleural ni neumotórax. Pleura y pericardio sin alteraciones. Grandes vasos de trayecto conservado. El tronco de la arteria pulmonar mide 30 mm. Corazón de tamaño normal. Calcificación parietal de arterias coronarias. No se observan adenopatías mediastínicas. Nódulo suprarrenal izquierdo de 30mm, de densidad 17 UH en este estudio sin contraste endovenoso. Pequeños focos de menor densidad en esqueleto torácico posiblemente secundario a osteopenia.
Impresión: Pequeños nódulos bilaterales menores a 3 mm, inespecíficos. Ateromatosis coronaria. Nódulo suprarrenal izquierdo de naturaleza indeterminada.